TC de tórax
Antecedentes: Mieloma múltiple. Colección de pared torácica anterior y escapular derecha.
Descripción de hallazgos: Tráquea y bronquios permeables. No se observan focos de condensación ni nódulos mayores de 4 mm. Leve derrame pleural derecho. Aorta torácica y arteria pulmonar de calibre conservado. Corazón de tamaño normal. Linfonodos hiliares mediastínicos sin alteraciones. En la pared torácica posterior derecha se observa una masa de 11 cm de diámetro aproximadamente, de contornos lobulados, que compromete los músculos de la pared y se extiende al interior de la cavidad torácica. Esta lesión tiene una densidad intermedia, heterogénea con uso de contraste endovenoso, sus límites son mal definidos con el tejido muscular adyacente. Presenta compromiso destructivo de la octava costilla en su aspecto posterior. La séptima y novena costilla adyacentes contactan la lesión, sin signos de destrucción. En el resto de estructura ósea destaca un compromiso lítico difuso concordante con el antecedente clínico. Barras estabilización de columna dorsal con tornillos transpediculares en la región superior. En la pared torácica anterior no se observan colecciones ni procesos expansivos.
Impresión: Alteración difusa de la estructura ósea concordante con el antecedente de mieloma. Masa con densidad de partes blandas en la pared torácica derecha, con destrucción del aspecto posterior de la octava costilla derecha, que debe corresponder a un plasmocitoma.